TC de tórax
Hallazgos: Vía aérea central permeable. No se observa de condensación ni nódulos sospechosos. Pequeños nódulos bilaterales calcificados benignos. Persiste la banda atelectásica en LM. Superficies pleurales y pericardio sin alteraciones. Corazón de tamaño normal. Calcificaciones en arterias coronarias. Grandes vasos mediastínicos de calibre normal. Aorta elongada con placas parietales calcificadas en arco aórtico y aorta descendente. Diminución de tamaño de la masa axilar derecha, mide actualmente 25 x 28 mm (27 x 42 mm previamente), con pérdida parcial de los focos hipodensos descritos previamente. También han disminuido en número y tamaño las adenopatías axilares adyacentes, actualmente de hasta 7 mm (previamente 12 mm). No se observa linfonodos mediastínicos mayores a 10 mm. Tiroides de tamaño normal, nódulo hipodenso de 8 mm en el lóbulo tiroideo derecho y otro de 6 mm en el lóbulo tiroideo izquierdo. Calcificaciones en el espesor del tejido glandular mamaria bilateral. Nódulo mamario izquierdo en la unión de ambos cuadrantes inferiores discretamente de menor tamaño, mide 5 mm. Cambios degenerativos de la columna cervical baja y dorsal. Fractura por insuficiencia del cuerpo vertebral de L1, con compromiso de la plataforma superior y disminución de altura de menos de un 50%, sin cambios.
Impresión diagnóstica: Significativa disminución de tamaño de la masa axilar y las adenopatías adyacentes derechas. Ateromatosis aortocoronaria. Nódulos tiroideos.